TC DE TÓRAX

DESCRIPCIÓN DE HALLAZGOS:
Tráquea y bronquios permeables. Enfisema pulmonar centrolobulillar y paraseptal, mayor en los lóbulos superiores. Extensa condensación en el lóbulo inferior derecho y broncograma aéreo. En el espesor de esta condensación se visualiza disminución de calibre del bronquio fuente para el lóbulo inferior derecho. No se observa focos de necrosis ni una evidente masa en su espesor. Moderado derrame pleural derecho con signos de tabicación que no sigue las porciones gravitatorio-dependientes. No se visualiza evidentes engrosamientos nodulares pleurales. Leve derrame pleural izquierdo. Focos de aumento de densidad en vidrio esmerilado bilateral mayor en lóbulos superiores, regiones posteriores. El tronco de la pulmonar mide 30 mm. Corazón con aumento de tamaño de las cavidades derechas y dos defectos de llene en la aurícula derecha, sospechosos de trombos. Pericardio normal. Adenopatías mediastínicas paratraqueales, en ventana aorto-pulmonar, subcarinales e hiliares bilaterales, en algunas zonas con tendencia a formar conglomerados de hasta 3,6 cm de diámetro. Ateroesclerosis aórtica y de arterias coronarias. Glándulas suprarrenales normales. No se identifica lesiones óseas.

IMPRESIÓN:
Enfisema pulmonar. Extensa condensación en el lóbulo inferior derecho, asociado a la presencia de adenopatías hiliares y mediastínicas sospechoso de una enfermedad neoplásica. Derrame pleural derecho tabicado, moderado. Leve derrame pleural izquierdo. Defectos de llene en aurícula derecha que podrían corresponder a trombos. Aumento de calibre del tronco de la arteria pulmonar. Ateroesclerosis aórtica y de arterias coronarias.